Tomografía computada de tórax

Hallazgos:
Persiste una lesión en el lóbulo superior derecho que mide 4 x 2.9 cm. de diámetro, de estructura heterogénea, sin uso de contraste endovenoso, que según los antecedentes y la evolución corresponde a un quiste hidatídico. En su periferia sus contornos son mal delimitados y presenta leve aumento de atenuación en vidrio esmerilado adyacente y opacidades lineales que contactan con la superficie pleural. Leve condensación pulmonar adyacente. No se observa derrame pleural. Mínimo engrosamiento de la superficie pleural a derecha que corresponde a tejido adiposo. No se observan otros nódulos. Grandes vasos del mediastino y corazón sin cambios al comparar con estudios previos. No se observan adenopatías mediastínicas o hiliares. Adenoma suprarrenal derecho. En las regiones visibles del parénquima hepático no se observan alteraciones.

Impresión:
Quiste hidatídico derecho de contornos mal definidos, al comparar con estudios del año 2012 y con una reacción inflamatoria del parénquima pulmonar adyacente ¿rotura parcial?.